Informe de TC de tórax

Descripción de hallazgos:
Tráquea y bronquios centrales permeables. El examen confirma la presencia de una masa que compromete el segmento superior del lóbulo inferior izquierdo, mide 5 cm, rodeando la arteria pulmonar y la bifurcación del bronquio principal izquierdo, alcanzando hasta aproximadamente 3 cm de la carina. Determina oclusión del bronquio segmentario y disminución significativa del calibre de la arteria interlobar a este nivel. La masa descrita contacta ampliamente la pleura hacia posterior. No observo otros nódulos pulmonares sospechosos, hay atelectasia pasiva de los segmentos basales de ambos lóbulos inferiores, hacia posterior, que puede limitar la valoración. Derrame pleural bilateral, de leve cuantía, con adherencias a izquierda. El tronco de la arteria pulmonar mide 27 mm, existe material endoluminal hipodenso, ocupando parcialmente el lumen, en el origen de la arteria interlobar derecha, por su morfología probablemente corresponda a tromboembolismo no reciente. No observo dilatación de las arterias bronquiales. No observo dilatación del ventrículo derecho ni derrame pericárdico. La tiroides se ve aumentada globalmente de tamaño. Aorta torácica de calibre normal con calcificaciones parietales. Linfonodos aumentados de tamaño en la región aorto pulmonar, de 10 mm, prevascular, de 7 mm.

Impresión:
Masa del lóbulo inferior izquierdo, sugerente de neoplasia broncogénica. Tromboembolismo no reciente a derecha. Derrame bilateral. Bocio. Adenopatías ipsi laterales.